TOMOGRAFÍA COMPUTADA DE TÓRAX
HALLAZGOS: El bronquio fuente derecho se encuentra ocupado por contenido denso, probablemente hemático, asociado a atelectasia y condensación heterogénea de los lóbulos medio e inferior derecho, con burbujas aéreas en su interior. El árbol tráqueo-bronquial principal izquierdo está permeable. Derrame pleural leve derecho y leve neumotórax derecho. Tubo pleural en hemitórax derecho con extremo a nivel de la cisura menor. Fractura costal en dos segmentos en la 4ta, 5ta, 6ta, 7ma costillas derechas, con leve desplazamiento de las fracturas posteriores y cabalgamiento de las fracturas anterior. Fractura de arco posterior de 8va, 9ª y 10ª costillas derechas. Fractura cabalgada del segundo arco costal anterior izquierdo y fractura no desplazada del tercer arco costal anterior izquierdo. Corazón de tamaño normal. Pericardio sin alteraciones. Grandes vasos mediastínicos de trayecto y calibre normal. Los vasos subclavios derechos están permeables. Moderado enfisema de partes blandas de la pared torácica y región supraclavicular a derecha. Gas en el espacio extradural y mínimo neumomediastino. No se observa linfonodos mediastínicos aumentados de tamaño.
IMPRESIÓN DIAGNÓSTICA: Múltiples fracturas costales bilaterales, a derecha configurando un tórax volante. Signos de contusión - laceración pulmonar derecha. Contenido hemático del bronquio fuente derecho, con atelectasia de los lóbulos medio en inferior derecho. Neumotórax y leve derrame pleural a derecha. Moderado enfisema de partes blandas de la pared torácica, leve neumorraquis y mínimo neumomediastino.